TC DE TÓRAX
DESCRIPCIÓN DE HALLAZGOS: Aorta torácica de calibre y trayecto conservados en todos sus segmentos. Aorta abdominal y arterias iliacas comunes, iliacas internas e iliacas externas permeables y de calibre conservado. Tronco celiaco y arteria mesentérica superior permeables, sin áreas de estenosis. Arteria mesentérica inferior permeable. Arterias renales permeables, de calibre conservado, sin áreas de estenosis. No se observan formaciones aneurismáticas. Grandes vasos mediastínicos de trayecto normal Tronco de la arteria pulmonar de 19 mm de diámetro. Corazón de tamaño normal. Prótesis valvular mitral y aórtica. Se percibe ausencia completa de contraste en fases precocez y en fases tardías, persiste extenso defecto de llene de los segmentos apicales que mide aproximadamente 4 cm, que sugiere presencia de trombo. Clips hemostáticos en mediastino. No se observa colecciones perivalvulares. Leve cantidad de derrame pericárdico. Catéter ingresando por hemitórax derecho y vena cava superior, con su extremo distal en vena cava inferior infradiafragmático. Existe otro catéter con extremo distal en arco aórtico, sin presencia de trombos pericatéter. Tubos de drenajes, con extremo distal en pericardio anterior, y ambas bases pulmonares. Tubo orotraqueal con extremo distal a nivel de la carina. Sonda enteral con extremo distal en estómago. Múltiples linfonodos mediastínicos sin cambios con respecto a examen previo. Árbol traqueo-bronquial principal permeable. Extensas condensaciones de ambos lóbulos inferiores y del segmento posterior del lóbulo superior derecho y del segmento lingular inferior y apicoposterior del lóbulo superior izquierdo. Derrame pleural bilateral. Aumento de la densidad del tejido adiposo del mediastino y pared torácica anterior, sin colecciones delimitadas. Alambres de estereotomía media bien alineados, indemnes. Hígado de forma, tamaño y densidad normales, sin lesiones focales. Eje porto-espleno-mesentérico y venas hepáticas permeables. Vena cava inferior y venas iliacas comunes, iliacas internas e iliacas externas permeables, de calibre y trayecto normales. Vía biliar de calibre normal. Vesícula biliar no visualizada, clips quirúrgicos en su lecho. Páncreas y glándulas suprarrenales normales. Bazo de tamaño normal, múltiples imágenes hipodensas que se homogenizan en proyecciones tardías. Riñones, bien posicionados, de forma y tamaño normal, con múltiples lesiones hipovasculares, en cuña, bilaterales, no visualizadas en examen previo. No se observa hidronefrosis ni nefrolitiasis. Vejiga colapsada, con balón de sonda Foley en su interior. Útero de tamaño normal. No se observan masas anexiales. Estómago poco distendido. Intestino delgado y colon de disposición y calibre normales. No se observan linfonodos retroperitoneales mayores a 10 mm. Escaso liquido libre en pelvis y perihepático.
IMPRESIÓN: Gran defecto de llene sugerente de trombo intracardiaco que ocupa el tercio apical del ventrículo izquierdo. Extensas condensaciones de ambos lóbulos inferiores, língula y segmento apico-posterior izquierdo y segmento posterior del lóbulo superior derecho. Leve derrame pleural bilateral. Leve derrame pericárdico. Múltiples infartos renales bilaterales. Escaso líquido libre abdominal.